TC de tórax
Hallazgos: Árbol traqueo-bronquial principal permeable. No se observa imágenes de condensación ni nódulos sospechosos. Superficies pleurales normales. En este estudio no gatillado no se demostró alteraciones del pericardio. Corazón de tamaño normal. Calcificación del anillo mitral. Grandes vasos mediastínicos de trayecto y calibre normales. Calcificación de arterias coronarias. Placas calcificadas aisladas en aorta torácica y de vasos supraaórticos. No se observa linfonodos mediastínicos aumentados de tamaño. Esqueleto torácico sin lesiones traumáticas ni infiltrativas.
Impresión: Ateromatosis cálcica aorto coronaria y de vasos supraaórticos. Calcificación nodular del anillo mitral.